Informe de TC de tórax

Descripción de hallazgos:
Árbol tráqueo-bronquial principal permeable. Grandes vasos mediastínicos de trayecto y calibre normal. Los nódulos basales izquierdos, vistos en exámenes anteriores, actualmente constituyen pequeñas opacidades en vidrio esmerilado de menor tamaño. Leve ensifema paraseptal de los ápices pulmonares, sin cambios. Calcificaciones parietales nivel del cayado aórtico y de las arterias coronarias. No se observa derrame pleural. No se observa linfonodos mediastínicos aumentados de tamaño. Corazón de tamaño normal.

Impresión:
Control de aspergilosis invasiva, con significativa disminución de las lesiones nodulares descritas en exámenes previos. Ateromatosis aórtica y de las arterias coronarias.